Hallazgos: Adecuada opacificación de la arteria pulmonar y sus ramas. El tronco de la arteria pulmonar mide 2,7 cc. No se observa defectos de llenes sugerentes de trombos. Corazón de tamaño normal con relación VD/VI menor a 1. Grandes vasos mediastínicos de trayecto y calibre normal. No se observa linfonodos mediastínicos aumentados de tamaño. Árbol tráqueo-bronquial principal permeable. Pulmones bien insuflados. Moderado derrame pleural bilateral con atelectasia pasiva bilateral.
Impresión: Examen sin signos de TEP. Moderado derrame pleural bilateral asociado a atelectasias pasivas bilaterales.